TC DE TÓRAX
HALLAZGOS: Examen técnicamente adecuado, con correcta opacificación de la arteria pulmonar y sus ramas, así como del territorio arterial aórtico. Defecto de llenado centrales de las ramas segmentarias anterior y posterior de lóbulo superior derecho y basal lateral de lóbulo inferior izquierdo. El tronco de la arteria pulmonar mide 23 mm de diámetro. Acentuada cardiomegalia principalmente a expensas de ambas aurículas. La relación VD/VI es < a 1, sin embargo existe rectificación del septo interventricular. Moderado derrame pericárdico. Las porciones visibles de la aorta son de calibre conservado, sin identificarse imágenes sugerentes de disección ni pseudo aneurismas. Ateromatosis calcificada aórtica, coronaria, y en el origen de los troncos supraaórticos y de las ramas viscerales abdominales visibles. El resto los ambas vasos mediastínicos este calibre conservado, destacando elongación del tronco braquiocefálico. No se observan adenopatías hiliares ni mediastínicas. Derrame pleural bilateral, mínima a derecha y leve a izquierda. Árbol traqueobronquial principal permeable, con algunas secreciones. Engrosamiento septal asociado a algunas imágenes de relleno alveolar, probablemente reflejo de edema pulmonar. Atelectasias subsegmentarias basales izquierdas bilaterales. No se observan focos de condensación No se observan nódulos sospechosos mayores de 5 mm. Esqueleto torácico sin lesiones traumáticas ni infiltrativas evidentes.
IMPRESIÓN: Tromboembolismo pulmonar en ramas segmentarias anterior y posterior del lóbulo superior derecho, y basal lateral del lóbulo inferior izquierdo, asociado a algunos signos de sobrecarga derecha y a moderado derrame pericárdico. Derrame pleural bilateral, mínimo a derecha e leve a izquierda, asociado a algunas atelectasias subsegmentarias bibasales. Signos de leve edema pulmonar. Acentuada cardiomegalia. Ateromatosis calcificada aortocoronaria y en el origen de los troncos supraaórticos y ramas viscerales abdominales visibles.